Tomografía computada de tórax

Hallazgos:
Examen técnicamente limitado con artefacto de movimiento. No se observan defectos de llene en el árbol arterial pulmonar que sugieran trombos. Dilatación de la arteria pulmonar que mide 40 mm de diámetro. Resto de los grandes vasos mediastínicos de trayecto y calibre normales. Cámaras cardiacas de tamaño conservado, con relación VD/VI < 1. Pequeña calcificación en el arco aórtico. Superficie del pericardio sin alteraciones. Tráquea y bronquios principales permeables. Cánula de traqueostomía bien situada. Extenso compromiso en vidrio esmerilado bilateral y condensación, de mayor extensión que en estudio anterior y con disminución de los volúmenes pulmonares. Foco de condensación en el lóbulo superior derecho, de leve mayor extensión Leve disminución del derrame pleural bilateral. No se observa nódulos sospechosos. Catéter venoso central subclavio derecho con su extremo distal insinuado en aurícula derecha. No se observan linfonodos mediastínicos mayores de 10 mm. Esqueleto torácico sin lesiones traumáticas ni infiltrativas evidentes. Osteocondrosis dorso-lumbar. Sonda enteral infradiafragmática. Ascitis leve.

Impresión diagnóstica:
Examen sin evidencias de tromboembolismo pulmonar. Foco de condensación en el LSD de leve mayor extensión. Extensas opacidades en vidrio esmerilado y relleno alveolar bilateral concordante con el antecedente clínico de edema inflamatorio. Derrame pleural bilateral de leve menor cuantía. Dilatación de la arteria pulmonar. Ateromatosis aortica cálcica leve.